Tomografía computada de tórax
Antecedentes clínicos: Obs tromboembolismo pulmonar. CA gástrico etapa IV.
Hallazgos: En el territorio vascular pulmonar no se observan defectos de llene que sugieran tromboembolismo. El tronco de la arteria pulmonar de calibre normal. La relación VD - VI es menor de 1. Derrame pleural moderado a derecha y leve a izquirda, de leve mayor cuantía que en estudio previo. Ha aumentado el compromiso pulmonar bilateral al comparar con estudio anterior que se caracteriza por opacidades de relleno alveolar y vidrio esmerilado distribución peribronquial y periférica, algunas de morfología nodular. Adenopatías mediastínicas e hiliares de mayor tamaño en estudio anterior. No se observan lesiones óseas. Aumento líquido libre intraabdominal y la lesiones focales hepáticas.
Impresión: Examen sin hallazgos sugerentes de tromboembolismo pulmonar. Aumento de derrame pleural bilateral. Aumento del compromiso parenquimatoso pulmonar, que dado su evolución posiblemente corresponden a diseminación de su enfermedad. Aumento tamaño adenopatías hiliares y mediastínicas.